Tomografía computada de tórax
Descripción de hallazgos: En la superficie pleural posterior, en relación al lóbulo superior derecho se observa una masa lobulada de 6.2 x 5.2 cm, que presenta realce heterogéneo tras la administración de medio de contraste, que
Impresión: Se observan otros nódulos de ubicación pleural basales derechos, el mayor de 14 mm No se observa derrame pleural. En el parénquima pulmonar se observa compromiso de aspecto reticular que predomina en ambas bases, asociado a algunas bronquiectasias por tracción, principalmente basales derechas. Pequeño nódulo de 4 mm en el segmento superior del lóbulo inferior derecho. Enfisema paraseptal en ambos lóbulos superiores. Grandes vasos mediastínicos y corazón de tamaño normal. Se observan algunos linfonodos mediastínicos en ventana aorto pulmonar, paratraqueales superiores y subcarinal menores de 10 mm. IR: Masa de aspecto neoplásico en el hemitórax derecho y nódulos pleurales derechos. Puede corresponder a una masa pulmonar periférica con invasión y metástasis pleurales. Los hallazgos descritos en el parénquima pulmonar son compatibles con enfermedad intersticial difuso, sin las características de UIP. Pequeño nódulo de 4 mm derecho de aspecto inespecífico. Leve enfisema paraseptal.